Hallazgos:
Árbol tráqueo-bronquial principal permeable. Pulmones bien insuflados, sin imágenes de condensación o nódulos sospechosos. Nódulo de 2 mm en el segmento superior del LID (imagen151). No se observa derrame pleural. Grandes vasos mediastínicos de trayecto y calibre normal. El VI de mayor tamaño que lo habitual. No se aprecia derrame pericárdico. No se observa linfonodos mediastínicos aumentados de tamaño. Masa retrocrural que corresponde a la proyección de una masa abdominal retroperitoneal. Superior a esta se observa una adenopatía retrocrural de 10 mm. Esqueleto óseo evaluado sin lesiones traumáticas evidentes.

Impresión:
Masa retrocrural adenopática.